Tomografía computada de tórax

Descripción de hallazgos:
Vía aérea principal permeable. Leve engrosamiento de paredes bronquiales. No se identifica imágenes de condensación ni nódulos sospechosos. No se reconoce derrame pleural. Grandes vasos mediastínicos de calibre y trayecto conservados. Ateromatosis calcificada aórtica. Corazón de tamaño normal. Ateromatosis calcificada de vasos coronarios. No se observa derrame pericárdico. No se debe reconocer adenopatías mediastínicas. Esqueleto sin lesiones traumáticas ni infiltrativas. Esteatosis hepática. Clips quirúrgicos en el lecho vesicular.

Impresión:
Ateromatosis calcificada aórtica y de vasos coronarios. Esteatosis hepática.